INFORME DE TC DE TÓRAX
DESCRIPCIÓN DE HALLAZGOS: Tráquea y bronquios principales permeables. Nódulo pulmonar no calcificado de 3 mm en el plano cisural menor a derecha. Nódulo de menos de 2 mm periférico en segmento lateral del lóbulo medio. Nódulo periférico, de 4.4 mm en este mismo segmento. Nódulo de 4 mm, periférico en segmento basal lateral del lóbulo inferior izquierdo. Bandas parenquimatosas densas, de aspecto atelectásico en ambas bases pulmonares. No observo derrame pleural. No observo adenopatías mediastínicas. Aorta y arteria pulmonar de calibre normal. Corazón de tamaño normal. No observo alteraciones pericárdicas.
IMPRESIÓN: Múltiples nódulos pulmonares no calcificados, de naturaleza indeterminada.